Informe de TC de tórax

Hallazgos:
Se obtiene contraste adecuado de la arteria pulmonar y sus ramas. El tronco de la arteria pulmonar se observa de calibre dentro de rangos normales. Dilatación de la rama derecha de la arteria pulmonar. No se observa defectos de llene sugerentes de trombos. Cámaras cardíacas derechas de tamaño normal. Hernia hiatal gigante. Focos de condensación en ambos lóbulos inferiores mayor a izquierda ¿aspiración?. El árbol tráqueo bronquial principal se observa permeable. En la mama izquierda se observa una zona de parénquima más denso y configuración nodular que se sugiere estudiar en forma dirigida.